Hallazgos: Árbol traqueobronquial principal permeable, con algunas secreciones traqueales bajas. No se identifica foco de condensación ni nódulos sospechosos. Atelectasia de segmentos basales anteromedial y lateral izquierdos, con leve ascenso del hemidiafragma ipsilateral. Derrame pleural laminar izquierdo. Leve cantidad de líquido pericárdico, con grosor de hasta 4 mm. Grandes vasos mediastínicos de trayecto y calibre normales. Corazón de tamaño normal. Han aparecido algunas adenopatías en espacio prevascular de hasta 8 mm. Esqueleto torácico sin lesiones de aspecto infiltrativo ni destructivas evidentes. Glándula tiroides aumentada de tamaño, con nódulos bilaterales de hasta 9 mm derecha. Leve engrosamiento parietal esofágico de aspecto edematoso.
Impresión: Mínimo derrame pericárdico y pleural izquierdo. Adenopatías mediastínicas, inespecíficas. Bocio multinodular.